Informe de TC de tórax

Hallazgos:
Adecuado contraste de la arteria pulmonar y sus ramas, no se identificaron defectos de llenado que sugieran trombos. Tronco de la arteria pulmonar de calibre normal. Corazón de tamaño normal, no se observa derrame pericárdico. Sonda enteral avanzada a abdomen. No se observa derrame pleural. Atelectasias segmentarias en los lóbulos inferiores, de menor tamaño. Nódulos pulmonares derechos, el mayor bilobulado adyacente a la cisura menor de 11 mm sólido en el segmento superior del lóbulo inferior, sin cambios. Catéter yugular izquierdo con extremo distal insinuado en vena cava superior. El resto del estudio no presenta cambios significativos.

Impresión:
Sin evidencia de tromboembolismo pulmonar.